Descripción de hallazgos:
Examen limitado por artefacto de movimiento. Árbol tráqueo-bronquial principal permeable. Algunos tapones mucosos en bronquios segmentarios y subsegmentarios posteriores del lóbulo superior derecho. Pulmones sin imágenes de condensación. Nódulo pulmonar sólido irregular en el segmento apical del lóbulo superior derecho, de aproximadamente 9 mm de diámetro máximo, con hipodensidad central que puede corresponder a un bronquio dilatado o a cavitación. Bandas parenquimatosas basales izquierdas, de aspecto residual.. Superficies pleurales y pericardio sin alteraciones. Corazón de tamaño normal. Grandes vasos mediastínicos de trayecto y calibre normales. No se observa linfonodos mediastínicos aumentados de tamaño. Reservorio de quimioterapia en región pectoral izquierda con catéter venoso con su extremo distal en la vena cava superior. No se observa lesiones óseas traumáticas ni destructivas.

Impresión:
Nódulo pulmonar en lóbulo superior derecho, no presente en estudio previo, de naturaleza indeterminada. Pudiera corresponder a una lesión inflamatoria. Se sugiere controlar en 3 meses.